Hallazgos:
Control linfoma, se compara con examen de 2018. Hallazgos. Vía aérea principal permeable. Cambios fibróticos en las regiones mediales de ambos pulmones, con aspecto de cambios actínicos. No se observa focos de condensación. Tampoco derrame pleural. Nódulos pulmonares bilaterales, uno del segmento anterior del lóbulo superior derecho que ha disminuido de 5 a 3 mm (imagen 123), los restantes nódulos permanecen sin variaciones significativas de tamaño. Glándula tiroides aumentada de tamaño. Grandes vasos mediastínicos permeables y de calibre normal. Reservorio quimioterapia pectoral derecho con extremo de catéter en vena cava superior. Corazón de tamaño normal, no se observa derrame pericárdico. Tampoco adenopatías. Sin cambios significativos el tejido con densidad partes blandas del mediastino anterior. Sin lesiones óseas de carácter infiltrativo.

Impresión:
Disminución de tamaño de un nódulo pulmonar del lóbulo superior derecho. El resto del estudio no muestra variaciones significativas que consignar.